TC de tórax
Hallazgos: Árbol traqueo-bronquial principal permeable. Pulmones adecuadamente, sin imágenes de condensación ni nódulos sospechosos. Superficies pleurales y pericardio sin alteraciones. Corazón de tamaño normal. Grandes vasos mediastínicos de trayecto y calibre normales. No se observan linfonodos mediastínicos aumentados de tamaño. Se observa fracturas conminutas por acuñamiento de tipo compresivo de los cuerpos vertebrales D6 y D7, sin compromiso del muro posterior. Articulaciones facetarias congruentes. Además dos rasgos de fracturas lineales que compromete las apófisis transversas derechas de las vertebras D5 y D6. Fractura lineal no desplazada del arco posterior de la 7ma costilla derecha.
Impresión: Fracturas de vertebras dorsales según lo descrito de aspecto estable. Fractura costal derecha no desplazada.